DESCRIPCIÓN DE HALLAZGOS:
No se observa neumotórax. No se observa derrame pleural. El árbol traqueobronquial se observa permeable. No se observa focos de contusión pulmonar. Grandes vasos mediastínicos sin alteraciones. Cámaras cardíacas de tamaño normal. No se observa derrame pericárdico.